Tomografía computada de tórax

Hallazgos:
Tráquea y bronquios principales permeables. Persiste atelectasia subtotal del campo pulmonar izquierdo, y persiste un nódulo de 2 mm basal lateral derecho. No observo nódulos pulmonares sospechosos. Enfisema pulmonar de carácter leve y predominio en lóbulos superiores. Derrame pleural con signos de pleurodesis a izquierda. Extensa calcificación aórtica coronaria. Mínimo derrame pleural derecho. No observo lesiones óseas.

Impresión:
Pequeño nódulo pulmonar basal derecho sin variación. Derrame pleural y signos de pleurodesis izquierda. Ateromatosis aorto-coronaria.